Tomografía computada de tórax
Hallazgos: Examen técnicamente adecuado, con buena opacificación del tronco de la arteria pulmonar y sus ramas. Defectos de llene predominantemente excéntricos, que no dilatan en forma significativa el vaso, en arteria para el lóbulo medio y arteria lobar inferior derecha, con extensión hacia ramas segmentarias medial del lóbulo medio derecho basales medial y lateral del lóbulo inferior derecho, compatible con trombos. El tronco de la arteria pulmonar de calibre normal, mide 23 mm. Los restantes grandes vasos mediastínicos de trayecto y calibre normales. Corazón de tamaño normal, con relación VD/VI <1. No se observa derrame pericárdico. Superficies pleurales sin alteraciones. No se observan adenopatías mediastínicas, hiliares ni axilares. Vía aérea central permeable. No se observan focos de condensación ni nódulos pulmonares sospechosos.
Impresión: Tromboembolismo pulmonar lobar inferior derecho y medio sin signos de sobrecarga derecha.